Tomografía computada de tórax

Hallazgos:
Árbol traqueo-bronquial principal permeable. Múltiples focos parcheados de vidrio esmerilado en todos los lóbulos pulmonares, de distribución periférica, asociado a leve engrosamiento intersticial con patrón en "crazy paving" en lóbulos superiores. Pequeños focos de condensación algunos en banda en el segmento superior del lóbulo inferior derecho. Atelectasia en banda en la língula. No se identifican nódulos sospechosos. Superficies pleurales y pericardio sin alteraciones. Corazón de tamaño normal. Grandes vasos mediastínicos de trayecto y calibre normales. No se observan linfonodos mediastínicos mayores de 10 mm. Esqueleto torácico sin lesiones infiltrativas ni traumáticas. Disminución de la densidad hepática difusa.

Impresión diagnóstica:
Hallazgos compatibles con neumonía multifocal, patrón altamente sospechoso de COVID-19. Esteatosis hepática.